Informe de TC de tórax

Hallazgos:
Tráquea y bronquios permeables y de calibre normal. En el lóbulo inferior derecho se observa una opacidad nodular de 6 mm de diámetro, sin cambios al comparar con estudio previo. Adyacente a éste, se observaba un nódulo en examen anterior, que ya no se observa. El nódulo pulmonar izquierdo de 4 mm no presenta variaciones de tamaño. No se observan otros nódulos. No se observan focos de condensación. Superficies pleurales normales. Grandes vasos de configuración y calibre conservado. Corazón de tamaño normal. No se observan linfonodos hiliares o medistínicos aumentados de tamaño. No se identifican lesiones óseas.

Impresión:
Opacidad nodular derecha y nódulo pulmonar izquierdo, sin cambios al comparar con estudio previo. El nódulo pulmonar del segmento posterior del lóbulo inferior derecho ya no se observa.